DESCRIPCIÓN DE HALLAZGOS: Estudio parcialmente limitado, en este contexto no se identifican defectos de llene categóricos en el árbol arterial pulmonar sugerentes de trombos. Menor representación de las ramas arteriales de la arteria pulmonar para lóbulo inferior izquierdo, que impresiona por artefacto de flujo en relación a atelectasia parcial del lóbulo inferior. Cámaras cardíacas de tamaño conservado. Tronco de la arteria pulmonar de calibre normal. Grandes vasos mediastínicos de calibre y trayecto normales. Vía venosa central subclavia derecha con extremo distal en vena cava superior. Superficies pleurales y pericardio sin alteraciones. Vía aérea central permeable. No se observan focos de condensación ni nódulos pulmonares de aspecto sospechoso. Blandas atelectásicas en ambas bases pulmonares, mayores la izquierda, donde se observa ascenso del hemidiafragma. No identifico adenopatías mediastínicas. Esqueleto torácico sin lesiones agresivas evidentes.
IMPRESIÓN: Estudio sin evidencia categórica de tromboembolismo pulmonar.